Hallazgos:
Examen limitado por artefacto de movimiento. Vía aérea principal permeable. Opacidades en vidrio esmerilado peribroncovasculares y subpleurales, parcialmente confluentes, de predominio en ambos lóbulos inferiores y en los segmentos posteriores de los lóbulos superiores, asociadas a engrosamiento septal liso bilateral. Atelectasias subsegmentarias bibasales. Persiste imagen parenquimatosa quística en el segmento apicoposterior del LSI, de leve menor tamaño que en estudio previo, actualmente mide 5 mm. Escaso derrame pleural izquierdo. No se observa derrame pleural derecho. Moderado derrame pericárdico, con aumento de tamaño cardíaco en forma global. Placas de ateroma calcificadas coronarias. Grandes vasos mediastínicos de trayecto normal. El tronco de la arteria pulmonar mide hasta 30 mm. Ateromatosis parcialmente calcificada de la aorta y vasos supraaórticos. No se observan linfonodos mediastínicos mayores de 10 mm. Acuñamiento anterior del cuerpo vertebral de L1, sin cambios..

Impresión:
Signos de congestión pulmonar asociados a derrame pleural izquierdo laminar, cardiomegalia y moderado derrame pericárdico. Las opacidades parcheadas del parénquima pulmonar pueden estar en contexto de congestión, o bien de cambios inflamatorios agregados. Correlacionar con antecedentes. Leve dilatación del tronco de la arteria pulmonar, sin cambios significativos con respecto estudio previo. Atelectasias subsegmentarias bibasales. Ateromatosis calcificada aortica, coronaria y de vasos supraaórticos. Acuñamiento vertebral de L1.